TC DE TÓRAX
DESCRIPCIÓN DE HALLAZGOS: Árbol traqueo-bronquial principal permeable. Vidrio esmerilado difuso parcheado, principalmente peribroncovascular y predominio en lóbulos superiores, con algunas bronquiectasias por tracción y septos gruesos, sin áreas de panal, presenta leve disminución del vidrio esmerilado en los lóbulos superiores. Sin cambios se mantiene el quiste bilobulado de 8 mm en segmento medial del lóbulo medio. Pequeños nódulos calcificados bilaterales, benignos. No se observa nódulos sospechosos. Leve enfisema pulmonar paraseptal. Superficies pleurales sin alteraciones. Corazón de tamaño normal. Pericardio sin alteraciones. Grandes vasos mediastínicos de calibre y trayecto conservado. Ateromatosis aórtica y de vasos supraaórticos parcialmente calcificada. No se identifican linfonodos mediastínicos mayores de 10 mm. Esqueleto torácico sin lesiones óseas agresivas. Hernia hiatal por deslizamiento, sin cambios.
IMPRESIÓN DIAGNÓSTICA: Control de enfermedad pulmonar intersticial no UIP, compatible con diagnóstico de referencia, con discreta disminución del vidrio esmerilado en los lóbulos superiores. Ateromatosis aórtica y de vasos supraaórticos. Resto del estudio sin cambios significativos que consignar.